Hallazgos: Árbol traqueo-bronquial principal permeable. Ascenso del hemidiafragma izquierdo. Sin imágenes de condensación ni nódulos pulmonares sospechosos. Superficies pleurales y pericardio sin alteraciones. Aumento del tamaño cardíaco, a expensas de la aurícula izquierda, con extensa calificación del anillo de la válvula mitral. Pericardio en estrecho contacto con el aspecto posterior del tercio distal del cuerpo del esternón, prácticamente sin plano de clivaje adiposo. No se observa derrame pericárdico. Grandes vasos mediastínicos de trayecto y calibre normales. Tenues calcificaciones parietales en aorta ascendente, en cayado y tronco braquiocefálico. No se observa linfonodos mediastínicos aumentados de tamaño. Esqueleto torácico sin evidencias de lesiones traumáticas ni destructivas. Nódulo tiroideo de aproximadamente 8 mm. Lesión hepática hipodensa de 18 mm de longitud en su eje mayor, posiblemente quística, en el segmento hepático IV. Cálculo vesicular de 25 mm.
Impresión: Signos de valvulopatía mitral y dilatación de la aurícula izquierda. Ateromatosis aórtica marginal. Colecistolitiasis. Nódulo tiroideo derecho.